TC de tórax

Hallazgos:
Examen técnicamente adecuado, con buena opacificación de la arteria pulmonar y sus ramas. No se observan defectos de llene en el árbol arterial pulmonar compatibles con trombos. Tronco de la arteria pulmonar de 24 mm de diámetro. Cámaras cardiacas de tamaño conservado, con relación VD/VI < 1. Grandes vasos mediastínicos sin alteraciones. Como variante anatómica se aprecia un origen bovino de la arteria carótida izquierda. No se observan linfonodos mediastínicos aumentados de tamaño. Superficies pleurales y pericardio sin alteraciones. Árbol traqueo-bronquial principal permeable. Parénquima pulmonar parcialmente evaluable por artefacto de movimiento. En estas condiciones los pulmones se observan adecuadamente insuflados, sin imágenes de condensación ni nódulos mayores a 3 mm. Esqueleto torácico sin lesiones. Incidentalmente se aprecia nódulo tiroideo izquierdo e 25 mm de diámetro, de etiología indeterminada.

Impresión diagnóstica:
Examen sin evidencias de tromboembolismo pulmonar. Nódulo tiroideo izquierdo, se sugiere evaluar con ecografía.